Tomografía computada de tórax
Antecedentes clínicos: Shock séptico de foco pulmonar.
Hallazgos: Cambios cicatriciales y bronquiectasias en el segmento anterior del lóbulo superior derecho. Ocupación de bronquios para los lóbulos inferiores y lóbulo medio, mayor probabilidad por secreciones. No se observan lesiones en dos bronquiales de aspecto nodular. Engrosamiento bronquial bilateral. Foco de condensación extenso en el lóbulo medio con broncograma aéreo y algunos focos de relleno alveolar en el lóbulo inferior derecho. En ambos lóbulos inferiores además se observan opacidades nodulares peribronquiales algunas con morfología de árbol en brote. Derrame pleural bilateral mayor derecha, sin signos de tabicación. Enfisema pulmonar de predominio centrolobulillar mayor en los lóbulos superiores. Adyacente a la cisura mayor derecha se observa un nódulo de 14 mm, de contorno espiculado y con leve retracción de la cisura, con densidad en rango sólido (imagen 76). Aorta torácica de calibre normal con placas de ateroma calcificadas. Calcificaciones en arterias coronarias. Aumento de calibre del tronco de la arteria pulmonar, mide 40 mm. Corazón aumentado de tamaño levemente. No se observan adenopatías hiliares o mediastínicas. No se observan lesiones óseas destructivas.
Impresión: Hallazgos compatibles con neumonía del lóbulo medio y bronquiolitis infecciosa basal bilateral. Moderados signos inflamatorios bronquiales con impactación mucosa de la vía aérea. Leve derrame pleural derecho y marginal izquierdo. Enfisema pulmonar. Nódulo pulmonar derecho de naturaleza indeterminada. Podría corresponder a una lesión neoplásica, por lo que sugiere controlar.